INFORME DE TC DE TÓRAX

HALLAZGOS:
Árbol traqueo-bronquial principales permeables. Persisten bronquiectasias basales. Disminución de los cambios inflamatorios bronquiales y las imágenes de impactación mucosa de la vía aérea. Han regresado casi completamente los focos de condensación de la regiones medias e inferiores y gran parte de los nódulos centrolobulillares que se observaban previamente. Persiste un leve aumento atenuación en vidrio esmerilado en el segmento anterior del lóbulo superior y nódulos centrolobulillares de predominio basal. Persisten las opacidades pleuropulmonares periféricas de predominio superior sin variaciones significativas. No se observa nódulos sospechosos. No se observa derrame pleural Corazón de tamaño normal. Pericardio fino Grandes vasos mediastínicos de trayecto y calibre normales Linfonodos mediastínicos aumentados de tamaño en región pre- aórtico y subcarinales el mayor de ellos de hasta 6 mm No se observa lesiones traumáticas ni infiltrativas en el esqueleto torácico

IMPRESIÓN:
Regresión parcial del compromiso infeccioso multifocal. Hallazgos sugerentes de fibroelastosis pulmonar, sin cambios significativos.